TC de tórax

Descripción de hallazgos:
Tráquea y bronquios principales permeables y de calibre normal. Bronquiectasias varicosas en el lóbulo superior, medio e inferior derecho. Persiste el engrosamiento bronquial difuso derecho, de mayor magnitud en el bronquio del lóbulo superior. Opacidad parenquimatosa retráctil en banda que respeta la cisura en el segmento anterior del lóbulo superior derecho, sin cambios significativos. Se observa un foco de condensación en el segmento posterior del lóbulo superior derecho peribroncovascular, mal delimitado, que respeta la cisura asociado a vidrio esmerilado , marginado por nódulos centrolobulillares en árbol en brote. Nódulo sólido del segmento posterior del lóbulo superior izquierdo de 3 mm, sin cambios (83). Leve enfisema centroacinar bilateral. No se observa derrame pleural ni neumotórax. Linfonodos menores a 2 mm en cadena mamaria derecha, no visibles en estudio previo. No se observa linfonodos mediastínicos mayores de 10 mm. Persiste linfonodo paracardíaco derecho, sin cambios. Corazón de tamaño normal. Sin derrame pericárdico. Grandes vasos mediastínicos de trayecto y calibre normal. La arteria pulmonar mide 30 mm. Placas de ateroma calcificadas en aorta, vasos supraaórticos y coronarios. Nódulos tiroideos en ambos lóbulos, que miden 7 mm a derecha y 5 mm a izquierda, en sus diámetros mayores. Esqueleto torácico sin lesiones infiltrativas ni traumáticas evidentes. Discopatía degenerativa de la columna dorsal.

Impresión diagnóstica:
Foco de condensación en el lóbulo superior derecho de probable origen inflamatorio-infeccioso. Bronquiectasias varicosas bilaterales. Fibroatelectasia en el segmento anterior del lóbulo superior derecho. Nódulo pulmonar sólido en el lóbulo superior izquierdo, indeterminado. Enfisema leve. Nódulos tiroideos bilaterales, inespecíficos. Ateromatosis aortocoronaria y de vasos supraaórticos.